TC DE TÓRAX
HALLAZGOS: Tráquea y bronquios fuentes permeables. El nódulo sólido en segmento apical del lóbulo superior derecho mide de 7 mm, con un leve cambio de su forma. El nódulo sólido de 10 mm en segmento superior del lóbulo inferior derecho, sin cambios. Ya no se observan las opacidades en vidrio esmerilado del lóbulo superior derecho. Imágenes quísticas aisladas en el lóbulo medio sin cambios. Grandes vasos mediastínicos de calibre conservado, aorta ascendente mide 34 mm, descendente 22 mm y tronco arteria pulmonar 22 mm. Placas calcificadas parietales aórticas. Corazón de tamaño normal. Calcificaciones en arterias coronarias. No se observa derrame pleural ni pericardico. Linfonodos periesofágicos y paracardíacos sin cambios . Dilatación del esófago con contenido liquido-aéreo en su interior.
IMPRESIÓN: Nódulos pulmonares derechos. El del lóbulo superior derecho con un leve aumento de tamaño. Ateromatosis calcificada aortica-coronaria. Dilatación esofágica en el contexto de su enfermedad de base.